TOMOGRAFÍA COMPUTADA DE TÓRAX

HALLAZGOS:
Árbol tráqueo-bronquial principal permeable. Como variante anatómica se observa bronquio accesorio que se origina del bronquio fuente derecho hacia el segmento apical del lobulo superior ipsilateral. Grandes vasos mediastínicos de trayecto y calibre normal. Placa ateromatosa cálcica en el arco aortico. Pulmones adecuadamente insuflados, sin sombras de condensación. Se observan numerosos nódulos en ambos campos pulmonares, de distribución al azar, el mayor de ellos de 15 mm en el segmento superior del lobulo inferior derecho. Pequeña imagen quistica de 6mm en el segmento apical del lobulo superior derecho. No se observa derrame pleural, ni neumotórax. No se observa linfonodos mediastínicos aumentados de tamaño. Corazón de tamaño normal. Cateter de quimioterapia con extremo distal en vena cava superior.

IMPRESIÓN:
Múltiples nódulos pulmonares bilaterales, compatibles con enfermedad metastásica. Ateromatosis calcica de la aorta.